TC de tórax
Descripción de hallazgos: En raíz aórtica y aorta ascendente de calibre normal. Moderada elongación de la aorta a nivel del cayado, con acodadura y leve disminución del calibre en la región del istmo, sin dilatación de arterias mamarias o evidencias de colaterales. La aorta ascendente mide 30 mm, el cayado aórtico mide 18 mm y la zona de menor diámetro en el istmo 16 mm. La aorta descendente proximal mide 20 mm. Corazón de tamaño normal. Pericardio sin alteraciones. Vena cava izquierda persistente, drenando en el seno coronario. Ausencia de tronco venoso braquiocefálico izquierdo. Linfonodos hiliares y mediastínicos de tamaño normal. Parénquima pulmonar de estructura conservada, sin focos de condensación ni nódulos mayores de 3 mm. Pequeños nódulos tiroideos.
Impresión: Hallazgos compatibles con pseudocoartación aórtica. Vena cava izquierda persistente con ausencia de tronco venoso braquiocefálico izquierdo como variante.